TC DE TÓRAX

DESCRIPCIÓN DE HALLAZGOS:
Árbol traqueo bronquial principal permeable. El nódulo del lóbulo medio derecho persiste sin variaciones y mide aprox. 6 mm, al igual que en estudio previo. No se observan nuevos nódulos. . Bandas atelectásicas en ambas bases pulmonares, y lóbulo medio, sin variación. No se observa derrame pleural. Aorta y arteria pulmonar de calibre normal. Corazón de tamaño normal. Persiste un nódulo inframamario de aprox 6 mm, a nivel de la pared torácica derecha, sin variaciones respecto a control previo.

IMPRESIÓN:
Control de nódulo pulmonar derecho, estable.